Informe de TC de tórax
Antecedentes: Disnea, dolor torácico, usuaria de corticoides.
Descripción de hallazgos: Tráquea y bronquios permeables, de calibre conservado. Ascenso diafragmático bilateral. Atelectasia en ambos lóbulos inferiores y el lóbulo medio, mayor en el lado izquierdo. Derrame pleural izquierdo leve y laminar a derecha. No se observan focos de condensación ni nódulos sospechosos. Leve dilatación de aorta ascendente, mide 41 mm en la porción tubular. Tronco de la arteria pulmonar de calibre conservado. Corazón prominente en el VI. Leve derrame pericárdico. No se observan linfonodos hiliares o mediastínicos aumentados de tamaño. Gruesas calcificaciones en el plano de la válvula aórtica. No se identifican lesiones óseas. Tiroides disminuida de volumen.
Impresión: Ascenso diafragmático bilateral y atelectasias basales bilaterales que impresionan en el contexto de una miopatía lúpica. Leve derrame pleural bilateral. Leve derrame pericárdico. Leve dilatación de la aorta ascendente.